Hallazgos:
Árbol traqueo-bronquial principal permeable. Algunas secreciones en la tráquea. No se observa imágenes de condensación ni nódulos de carácter sospechoso. Bandas atelectásicas basales izquierdas y en el lóbulo medio. Superficies pleurales y pericardio sin alteraciones. Corazón de tamaño normal. Grandes vasos mediastínicos de trayecto y calibre normales. Placas de ateroma parcialmente calcificadas del arco aórtico. Menor calibre de la vena yugular interna izquierda, que puede reflejar trombosis crónica. No se observa linfonodos mediastínicos aumentados de tamaño. Linfonodo de 5 mm en cadena mamaria interna derecha. Esqueleto torácico sin lesiones de aspecto agresivo. Espondilosis dorsal.

Impresión:
Ateromatosis aórtica. Menor calibre de la vena yugular interna izquierda que puede reflejar trombosis crónica. Pequeña adenopatía mamaria interna derecha, inespecífica.